Informe de TC de tórax

Descripción de hallazgos:
Árbol tráqueo-bronquial principal permeable. Pequeñp traqueocele posterolateral derecho en traquea proximal. Acúmulos de secreciones en traquea y bronquios principales. Grandes vasos mediastínicos de calibre normal. Discreta tortuosidad del tronco arterial braquiocefálico derecho. Placa calcificada aislada en arco aórtico. Linfonodos mediastínicos de tamaño en rangos normales. No se observa signos de enfermedad pulmonar intersticial. Nódulo solido de 3 mm en el segmento apicoposterior del lóbulo superior izquierdo y otro de 5 mm en el segmento superior del lóbulo inferior izquierdo. Imagen aislada de enfisema centrolobulillar en el lobulo inferior derecho. No se observa derrame pleural. Corazón de tamaño normal. Pericardio fino.

Impresión diagnóstica:
Sin evidencias de fibrosis pulmonar. Pequeños nódulos pulmonares de naturaleza indeterminada. Ateromatosis calcica aórtica leve.